Informe de TC de tórax

Hallazgos:
Examen técnicamente adecuado con buena opacificación de la arteria pulmonar y sus ramas. En rama subsegmentaria basal anterior del LID hay un defecto neto compatible con tromboembolismo, el resto de las ramas intrapulmonares se ve bien representada y sin defectos. Tronco de la arteria pulmonar de 26 mm de diámetro. Cámaras cardiacas de tamaño conservado, en relación a VI /VD menor a 1. Grandes vasos mediastínicos de calibre y trayecto conservado. Tráquea y bronquios principales permeables. Mínimo enfisema centro lobulillar y paraseptal en lóbulo superiores. Atelectasias basales bilaterales en relación a derrame pleural bilateral en leve cuantía. Derrame inter cisural derecho, de aspecto nodular , con múltiples Imágenes nodulares de hasta 8 mm . El lóbulo superior derecho se observa múltiples nódulos bien delimitados de entre 2 y 5 mm de diámetro. Nódulo de 3 mm calcificado en la superficie pleural lingular (Imagen 138). Derrame pleural bilateral, de leve cuantía, sin signos de tabicación. No se observa derrame pericárdico. Linfonodos hiliares derecho de hasta 13 mm de diámetro en su eje menor. Linfonodos pre vasculares, para traqueales derechos e izquierdos, en ventana aorto pulmonar y subcarinales de hasta 13 mm de diámetro menor. Esqueleto torácico sin lesiones infiltrativas ni traumáticas evidentes.

Impresión:
Tromboembolismo pulmonar en rama secundaria del LID, no hay evidencia de sobrecarga de VD. Nódulos pulmonares en lóbulo superior derecho , asociado a engrosamiento nodular de la pleura a derecha, especialmente en la cisura mayor, y adenopatías mediastínicas e hiliares. A plantear diagnóstico diferencial entre enfermedad granulomatosa o neoplásica. Atelectasias bi basales. Derrame pleural bi lateral, de leve cuantía.